Informe de TC de tórax
Hallazgos: Examen técnicamente adecuado, con buena opacificación de la arteria pulmonar y sus ramas. No se observan defectos de llene en el árbol arterial pulmonar compatibles con trombos. Tronco de la arteria pulmonar de 29 mm de diámetro. Cámaras cardiacas de tamaño conservado, con relación VD/VI < 1. Pericardio sin alteraciones. Grandes vasos mediastínicos sin alteraciones. No se observan linfonodos mediastínicos aumentados de tamaño. Leve derrame pleural bilateral, asociado a atelectasia pasiva parcial de ambos lóbulos inferiores. Tubo traqueal de 65 mm de la carina. No se observa condensación ni nódulos. Atelectasias subsegmentarias en lóbulo medio. Esqueleto torácico sin lesiones. Sonda enteral con su extremo en estomago.
Impresión: Examen sin evidencias de tromboembolismo pulmonar. Leve derrame pleural bilateral, asociado a atelectasia parcial de ambos lóbulos inferiores.